Tomografía computada de tórax

Hallazgos:
Opacidad pulmonar que compromete parcialmente el segmento apical y posterior del lóbulo superior derecho y el segmento basal superior del lóbulo inferior ipsilateral y que se extiende al hilio ipsilateral Dicha opacidad se asocia a broncograma a aéreo y presenta una cavitación de aproximadamente 61 x 68 mm sin nivel líquido, asociada a disminución de volumen del campo pulmonar superior derecho, con hiperinsuflación compensatoria contralateral y bandas de aspecto atelectásico. Algunas opacidades en vidrio esmerilado parcheadas en el segmento apical y anterior del lóbulo superior derecho, Opacidad pulmonar en el segmento apicoposterior del lóbulo superior izquierdo, de base pleural, que contacta la cisura y se asocia algunas bronquiolectasias por tracción. Lesión planar en el segmento apico posterior del lóbulo superior izquierdo (imagen 114), de aproximadamente 20 mm, de bordes espiculados, que contacta y retrae levemente la cisura adyacente. Nódulo pulmonar mixto del segmento superior del lóbulo pulmonar inferior izquierdo (imagen 160) de aproximadamente 7 mm, con un halo en vidrio esmerilado. Se observan además un dos nódulos pulmonares , ubicados en el segmento superior del lóbulo inferior derecho (imagen 171) y en el segmento basal posterior del lóbulo inferior ipsilateral (imagen 254) de hasta 8 mm. Moderado enfisema pulmonar centrolobulillar y paraseptal bilateral, más acentuado en los lóbulos superiores. Bandas atelectásicas bibasales en ambas bases pulmonares. Árbol traqueo-bronquial principal permeable No se observa derrame pleural. Leve derrame pericárdico. Grandes vasos mediastínicos de calibre y trayecto habitual. Ateromatosis calcificada aórtica, troncos supraaórticos y plano valvular aórtico. Corazón de tamaño normal. No se identifican adenopatías mediastínicas. No se observan lesiones óseas destructivas. Secuela de fractura del arco anterior de la segunda costilla derecha.

Impresión:
Condensación cavitada que se extiende en el lóbulo superior y segmento basal superior del lóbulo inferior a derecha, asociada a elementos retráctiles. Considerar origen inflamatorio-infeccioso versus neoplásico, Lesión planar izquierda de contornos espiculados en el plano axial adyacente a la cisura mayor que se sugiere controlar. Nódulo pulmonar mixto izquierdo, se puede estar en contexto inflamatorio o neoplásico, Controlar en 3 meses. Nódulos pulmonares sólidos bilaterales de naturaleza indeterminada. Opacidad de aspecto secuelar en lóbulo superior izquierdo. Moderado enfisema pulmonar bilateral. Leve derrame pericárdico. Ateromatosis calcificada aórtica, troncos supraaórticos y plano valvular aórtico.